TC de tórax

Descripción de hallazgos:
Arbol tráqueo bronquial principal permeables. Leve engrosamiento difuso de las paredes bronquiales. Pulmones adecuadamente insuflados, sin imágenes de condensación ni nódulos. Pequeñas bandas atelectásicas bibasales. Superficies pleurales sin alteraciones. Corazón de tamaño normal. Pericardio sin alteraciones. Grandes vasos mediastínicos de trayecto y calibre conservados. Arterias bronquiales se originan de aorta descendente proximal, son levemente prominentes. No se observa linfonodos mediastínicos aumentados de tamaño. Esqueleto torácico sin alteraciones. Elementos de fijación en epífisis proximal de húmero izquierdo parcialmente visualizada.

Impresión:
Leves cambios inflamatorios bronquiales.